TC de tórax
Hallazgos: Tráquea y bronquios principales permeables. El compromiso pulmonar difuso bilateral caracterizado por densidades en vidrio esmerilado, reticulo intralobulillar y bronquiectasias por tracción no ha variado significativamente. Han aparecido focos de condensación en ambos lobulos inferiores y aumento de grosor del intersticio axial peribroncovascular . Tubo de drenaje pleural derecho con su extremo distal en el tercio superior, sin evidencias de derrame ni presencia de aire a este nivel. Extenso enfisema subcutáneo y de los músculos pectorales. Corazón aumentado de tamaño. No se observa derrame pericárdico. Catéter de medición de arteria pulmonar ingresando por vena yugular interna derecha con su extremo distal en arteria interlobar derecha. Catéter venoso central ingresando por vena subclavia derecha con su extremo distal en vena cava superior. Sonda gástrica con su extremo distal situación intraabdominal. Grandes vasos mediastínicos de calibre normal. Linfonodos mediastínicos aumentados de tamaño, midiendo hasta 14 mm de diámetro.
Impresión diagnóstica: Enfermedad pulmonar difusa con signos de fibrosis, sin atributos de especificidad. Condensaciones pulmonares bilaterales y derrame pleural bilateral.